Informe de TC de tórax

Hallazgos:
Árbol tráqueo-bronquial principal permeable. Grandes vasos mediastínicos de trayecto y calibre normal. Tronco de arteria pulmonar de calibre normal, mide 24mm. No se observan imágenes de condensación. Leve enfisema paraseptal en de predominio en ambos vértices. Tenues opacidades en vidrio esmerilado y pequeñas áreas quísticas en los segmentos posteriores de ambas bases. Nódulos calcificados bilaterales, menores de 3mm. Nódulo sólido de 3 mm en el segmento basal posterior del LID. No se observa derrame pleural. No se observa linfonodos mediastínicos aumentados de tamaño. Corazón de tamaño normal. No se observa derrame pericardico.

Impresión:
Nódulo sólido de 3mm en el LID, de naturaleza indeterminada. Los hallazgos descritos en el parénquima pulmonar pudiesen corresponder a focos de neumonía descamativa, si es que existe el antecedente de tabaquismo.